TC de tórax

Hallazgos:
Árbol traqueo-bronquial principal permeable. Algunas bronquiectasias con disminución de volumen y atelectasia parcial del lóbulo superior izquierdo, donde se identifica la presencia de pequeños nódulos, algunos calcificados de aspecto cicatricial. También se identifican pequeños nódulos pulmonares en el segmento superior del lóbulo inferior derecho, algunos de ellos calcificados y otros agrupados (imagen 59) asociados a tenue vidrio esmerilado. No observo focos de condensación ni nódulos pulmonares sospechosos. Fino retículo subpleural en segmentos posteriores de lóbulo inferior derecho, inespecífico. No se observan elementos de panalización. Algunos nódulos sólidos parcialmente calcificados, benignos y otros de morfología triangular, que impresionan corresponder a linfonodos intrapulmonares. Mínimo enfisema. Pericardio sin alteraciones. No se observa derrame pleural. Corazón de tamaño normal. Mínimas placas calcificadas en vasos coronarios. Grandes vasos mediastínicos de trayecto y calibre normal. El tronco de la arteria pulmonar mide 28 mm. Linfonodo hiliar izquierdo de 11 mm. También se identifican algunos linfonodos en espacio prevascular de hasta 7 mm y paraaórticos de hasta 6 mm. Esqueleto torácico sin lesiones traumáticas ni destructivas evidentes. Bazo de 13,7 cm en su eje axial mayor.

Impresión diagnóstica:
Bronquiectasias y atelectasia parcial del lóbulo superior izquierdo, de aspecto cicatricial. Pequeños nódulos agrupados en segmento superior del lóbulo inferior izquierdo asociados a tenue vidrio esmerilado que pudieran ser de origen inflamatorio infeccioso. Pequeña adenopatía hiliar izquierda, inespecífica. Ateromatosis coronaria. Esplenomegalia.